Informe de TC de tórax

Hallazgos:
Se logra adecuada opacificación del tronco de la arteria pulmonar, sus ramas principales, lobares y segmentarias no identificando defecto de llene sugerente de trombo en su interior. Tronco arteria pulmonar: 26 mm Aorta y troncos supraaórticos de diámetro y trayecto conservado. Árbol tráqueo-bronquial principal permeable. Pulmones bien insuflados, sin sombras de condensación. No se observa derrame pleural. No se observa linfonodos mediastínicos aumentados de tamaño. Corazón aumentado de tamaño en forma global.

Impresión:
Examen negativo para tromboembolismo pulmonar.